HALLAZGOS:
Árbol tráqueo-bronquial principal permeable, de calibre conservado. Pulmones moderadamente insuflados. Se observa un nódulo de 4 mm sólido, en el segmento apical del lóbulo superior derecho, visible y sin cambios respecto de examen previo. Leve engrosamiento de septos interlobulillares y bandas atelectásicas en segmentos basales bilateral. No se observa foco de condensación. Aorta ascendente y descendente de calibre aumentado. Aorta ascendente mide 41 mm y la descendente 35 mm. Arteria pulmonar de calibre normal, mide 26 mm. Escasas calcificaciones parietales en aorta y arterias coronarias. No se observa linfonodos aumentados de tamaño. No se observa derrame pleural. Corazón de tamaño normal. En abdomen se observa riñones bien posicionados, de forma y tamaño normal, con moderada hidronefrosis a derecha, cuya etiología no es posible determinar por este examen.

IMPRESIÓN DIAGNÓSTICA:
Nódulo pulmonar de naturaleza indeterminada, estable desde el año 2009. Leve aumento de calibre de la aorta ascendente. Hidronefrosis derecha.